Informe de TC de tórax
Hallazgos: Lesiones líticas en varios cuerpos vertebrales dorsales y en las vértebras lumbares visibles. Lesiones líticas esternales con aumento de partes blandas adyacente. Adenopatías mediastinicas paratraqueales y subcarinales, las mayores de 2 cm. de diámetro aproximadamente. Numerosos nódulos pulmonares, el mayor de 11 mm de diámetro en el segmento anterior del lobulo superior derecho. Arbol traqueobronquial permeable. Cámaras cardíacas de tamaño normal. Nodulo solido subcutáneo en la pared dorsal izquierda.
Impresión: Imágenes compatibles con metástasis pulmonares, óseas y mediastínicas.